Tomografía computada de tórax
Descripción de hallazgos: Tubo traqueal bien situado. Atelectasias subpleurales posteriores bilaterales. Enfisema pulmonar de predominio paraseptal leve. No se observan focos de condensación ni nódulos mayores de 5 mm. Superficies pleurales normales. Vía venosa con extremo insinuado en la vena cava superior. Aorta torácica de trayecto y calibre conservado. Arteria pulmonar de calibre normal. Placas de ateroma en arterias coronarias. Corazón de tamaño normal. Linfonodos hiliares y mediastínicos de tamaño normal. Estructura ósea sin lesiones destructivas o infiltrativas.
Impresión diagnóstica: Atelectasias posteriores bilaterales. Leve enfisema pulmonar.